Informe de TC de tórax

Hallazgos:
Árbol traqueobronquial principal permeable. No se observa focos de condensación pulmonar. No se evidencian signos de compromiso pulmonar intersticial. No hay signos de derrame pleural ni neumotórax. Grandes vasos mediastínicos de calibre y trayecto conservado. Corazón de tamaño normal.

Impresión diagnóstica:
Examen sin hallazgos de significado patológico.